Informe de TC de tórax

Hallazgos:
Árbol traqueo bronquial principal permeable. Nódulo hipodenso en el lumen traqueal superior, probablemente impactación mucosa. No se observa focos de condensación ni nódulos pulmonares mayores a 5 mm. Atelectasias subsegmentarias bibasales y atelectasia parcial lingular. Leve derrame pleural bilateral. Corazón de tamaño normal. No observo derrame pericárdico. Grandes vasos mediastínicos de calibre y trayecto normales. No observo linfonodos mediastínicos aumentados de tamaño. Esqueleto torácico sin lesiones traumáticas ni infiltrativas evidentes. Disminución difusa de la densidad hepática compatible con esteatosis.

Impresión diagnóstica:
Atelectasias subsegmentarias bilaterales. Leve derrame pleural bilateral.